TOMOGRAFÍA COMPUTADA DE TÓRAX

DESCRIPCIÓN DE HALLAZGOS:
Tráquea y bronquios principales permeables, de calibre normal. En relación a los segmentos posteriores bilateral del lóbulo inferior izquierdo se observa disminución del volumen y bronquiectasias-bronquiolectasias agrupadas, sin variacion respecto al examen previo. No se ve fibrosis cortical ni panalizacion. No se observa derrame pleural. Grandes vasos de trayecto normal. La aorta ascendente mide 33 mm y la descendente 24 mm. El tronco de la arteria pulmonar se encuentra levemente aumentada en su diámetro, mide 34 mm. Corazón de tamaño normal. No observo derrame pericárdico. Algunos linfonodos mediastínicos calcificados.

IMPRESIÓN:
Bronquiectasias agrupadas en los segmentos posterior y lateral del lóbulo inferior izquierdo asociada a áreas de fibrosis peribronquial, estable. Leve dilatación de la arteria pulmonar.